Informe de TC de tórax
Hallazgos: Tráquea y bronquios permeables. Pequeñas bronquiectasias descritas previamente. No se identifican focos de condensación o nódulos mayores de 3 mm. Opacidades lineales residuales sin cambios. Engrosamiento pleural posterior derecho que estaba presente en estudios anteriores, sin cambios. Aorta torácica y arteria pulmonar de calibre conservado. Corazón de tamaño normal. Leve cantidad líquido pericárdico. No se observan adenopatías hiliares o mediastínicas. Linfonodos cervicales inferiores y axilares normales. Estructura ósea sin lesiones destructivas o infiltrativas.